TC de tórax

Descripción de hallazgos:
La medición del calcio coronario es de 2154,9 UA (percentil 99). Calcificaciones del plano valvular aórtico. Nódulos sólidos poligonales periféricos de hasta 4 mm en lóbulo medio (imagen 219 y 232) y língula (imagen 229), sugerentes de linfonodos intrapulmonares. Resto del parénquima pulmonar sin alteraciones. Hígado forma y tamaño normales, con disminución difusa de su densidad.

Impresión:
Índice de Agatson de 2154,9 UA (calcificación muy severa). Esclerosis cálcica de la válvula aórtica. Esteatosis hepática.